TC de tórax

Descripción de hallazgos:
Árbol traqueo-bronquial principal permeable. Leve engrosamiento de las paredes bronquiales. Bronquiectasias cilíndricas en el segmento superior del LII. Secreciones en los bronquios distales y bronquios fuentes. Moderado enfisema paraseptal y centrolobulillar, con bulas de hasta 13 mm en el segmento apicoposterior del LSI. No se aprecia nódulos pulmonares mayores de 5 mm. Pequeños nódulos calcificados en el lóbulo inferior izquierdo, benignos. No se identifica imágenes de condensación, derrame pleural ni neumotórax. Corazón de tamaño normal. Placas calcificadas en arterias coronarias. Pericardio sin alteraciones. Grandes vasos mediastínicos de trayecto y calibre normales. Ateromatosis cálcica en aorta ascendente, arco aórtico, ramas supra-aórticas y aorta descendente. No se observa linfonodos mediastínicos aumentados de tamaño, hay algunos calcificados. Esqueleto torácico sin lesiones traumáticas ni infiltrativas evidentes. Imagen nodular de aspecto quístico en el tejido adiposo subcutáneo dorsal superior izquierdo, de 30 mm. Calcificación en el plano subcutáneo la región cervical inferior, inespecífica, de 10 mm.

Impresión diagnóstica:
Moderado enfisema pulmonar. Bronquiectasias en LII. Ateromatosis aortocoronaria. Lesión quística subcutánea dorsal superior izquierda.